TOMOGRAFÍA COMPUTADA DE TÓRAX
DESCRIPCIÓN DE HALLAZGOS: Tráquea y bronquios principales permeables. Marcado engrosamiento de la pared bronquial difuso. Leve disminución de calibre del diámetro transverso de la tráquea en el tercio medio, con diámetro mínimo de 7,5 mm versus 12 mm hacia distal, medido a la altura de origen de los troncos supraaórticos. Nódulos de distribución centrolobulillar en todos los lóbulos, más evidente en el lóbulo inferior derecho, algunos de ellos con morfología de “árbol en brote”, se asocia a bronquiolectasias de similar distribución y a pequeños focos de relleno alveolar periféricos en la língula y la base derecha. Disminución difusa de la densidad del parénquima pulmonar y del calibre de los vasos, posiblemente por atrapamiento aéreo. No se identifica nódulos de morfología sospechosa. Superficies pleurales y pericardio sin alteraciones. Corazón de tamaño normal. Calcificaciones del plano valvular aórtico. El tronco de la arteria pulmonar mide 30 mm de diámetro. Ateromatosis de la aorta torácica y vasos supraaórticos. No se observa adenopatías. Esqueleto torácico sin lesiones óseas de aspecto agresivo. Hernia hiatal pequeña por deslizamiento.
IMPRESIÓN: Signos de enfermedad de la vía aérea y de bronquiolitis infecciosa. Ateromatosis aórtica y de vasos supraaórticos.